Informe de TC de tórax
Descripción de hallazgos: Examen técnicamente adecuado, con buena opacificación de la arteria pulmonar y sus ramas. Defecto de llenado parcial en la rama para el segmento posterior del LSD, compatible con trombo. Tronco de la arteria pulmonar de calibre normal, mide 27 mm de diámetro. Cámaras cardiacas de tamaño conservado, con relación VD/VI < 1. Calcificaciones del plano valvular aórtico y de coronarias. Ateromatosis parcialmente calcificada de aorta y vasos supraaórticos, con algunas placas no calcificadas de superficie irregular en la aorta descendente. Catéter venoso central yugular derecho con extremo en vena cava superior. No se observan linfonodos mediastínicos aumentados de tamaño. Superficies pleurales y pericardio sin alteraciones. Árbol traqueo-bronquial principal permeable. Tubo endotraqueal con extremo a 45 mm de la carina. Pulmones sin nódulos sospechosos. Han disminuido en densidad las opacidades en vidrio esmerilado y relleno alveolar bilaterales, visualizándose actualmente focos de condensación en regiones en declive de lóbulos superiores (paciente en prono). Ha disminuido el engrosamiento septal asociado. Esqueleto torácico sin lesiones traumáticas ni infiltrativas. Cambios degenerativos de la columna dorsal. Sonda enteral con extremo infradiafragmático. Aumento de densidad de partes blandas de la pared abdominal en el flanco izquierdo.
Impresión: Tromboembolismo pulmonar agudo en rama segmentaria del LSD, sin signos de sobrecarga ventricular. Disminución de la densidad de algunas opacidades pulmonares, con aparición de focos de condensación en zonas en declive. Ateromatosis aortocoronaria y de vasos supraaórticos.